TOMOGRAFÍA COMPUTADA DE TÓRAX
HALLAZGOS: El nódulo del lóbulo inferior izquierdo ha desaparecido. En dicho lugar se observa sólo una imagen lineal de aspecto cicatricial. No han aparecido otras lesiones nodulares. En ambos pulmones se observa algunas zonas con nódulos centrolobulillares que pueden corresponder a compromiso inflamatorio de la vía aérea pequeña. El árbol tráqueo-bronquial se observa permeable. No se observa linfonodos mediastínicos aumentados de tamaño. Placas calcificadas en las paredes del arco aórtico. Cámaras cardíacas de tamaño normal. Calcificaciones en arterias coronarias.
IMPRESIÓN DIAGNÓSTICA: Desapacirición de nódulo pulmonar, siendo reemplazado por una imagen lineal de aspecto cicactricial. Ateromatosis calcica aortica y coronaria.